Tomografía computada de tórax
Hallazgos: Árbol traqueo-bronquial principal permeable. No se observan focos de consolidación pulmonar. No se observa nódulos pulmonares mayores de 4 mm. Pequeña imagen quística pulmonar de aproximadamente 3 mm, sin cambios con respecto a estudio previo (Imagen 161). Superficies pleurales y pericardio sin alteraciones. Corazón de tamaño normal. Grandes vasos mediastínicos de calibre y trayecto normales. No se observa linfonodos aumentados de tamaño. Esqueleto torácico sin evidencia de lesiones traumáticas ni infiltrativas. Hernia hiatal.
Impresión diagnóstica: Examen sin hallazgos de diseminación secundaria.